Informe de TC de tórax

Descripción de hallazgos:
En el lóbulo superior derecho se observa un nódulo triangular, de aspecto neoplásico que mide 2 x 2,4 cm de diámetro. En el resto del parénquima se observan múltiples nódulos de aspecto metastásico, el mayor de ellos ubicado en el lóbulo superior izquierdo, periférico, de 6 mm. No se observa derrame pleural. Ateromatosis aórtica. Corazón de tamaño normal. Leve derrame pericárdico. Adenopatías paratraqueales superiores e inferiores, de hasta 1,1 cm. Lesión lítica del arco lateral de 6° costilla izquierda asociado a fractura. Lesiones líticas de cuerpo vertebral de T9, T10 y T12.

Impresión:
Nódulo pulmonar apical derecho de aspecto neoplásico. Metástasis pulmonares. Adenopatías mediastínicas. Lesión lítica costal izquierda y de cuerpos vertebrales compatibles con implantes secundarios.